Descripción de hallazgos:
Árbol traqueo-bronquial principal permeable. Traqueocele posterolateral derecho de 14 mm, no complicado. Enfisema centrolobulillar confluente y mínimo paraseptal. Atelectasias de predominio en segmentos posteriores y en ambos lóbulos inferiores. No se observan focos de condensación ni nódulos pulmonares que mayores de 5 mm. Han desaparecido los signos de edema pulmonar visualizados en el estudio previo. En el lóbulo inferior derecho se observan pequeñas opacidades peribronquiales, algunas de morfología nodular o de árbol en brote que sugiere cambios inflamatorios en la vía aérea distal. Derrame pleural bilateral, actualmente de leve a moderada cuantía, sin signos de loculación. Corazón de tamaño normal. Placas de ateroma calcificadas en arco y aorta descendente. Calcificaciones coronarias extensas. Cambios quirúrgicos de revascularización miocárdica. En la región inferior y anterior del tórax, lateralizado a derecha se observa una colección de 7,5 x 7,3 x 2,6 cm, que contacta con el parénquima pulmonar de hacía posterior, con la pared torácica anterior y se asocia a separación de los cabos de la esternotomía de hasta 6 mm. En el resto del mediastino se observa leve aumento de densidad el plano adiposo, escasas burbujas aéreas y leve cantidad de líquido. No se observan linfonodos mediastínicos aumentados de tamaño. Esqueleto tóracico sin lesiones traumáticas ni destructivas.

Impresión diagnóstica:
Opacidades nodulares periféricas en el lóbulo inferior derecho sugerente de un compromiso inflamatorio en la vía aérea distal. Derrame pleural bilateral leve a moderado. Colección hemática en la región anterior del tórax, adyacente al mediastino, lateralizado a derecha. Separación de los cabos de la esternotomía en la región inferior.